Descripción de hallazgos:
Examen técnicamente limitado por artefacto de movimientos. Presenta buena opacificación de la arteria pulmonar y sus ramas principales. No se observan defectos de llene en el árbol arterial pulmonar compatibles con trombos. Dilatación de ambas arterias pulmonares. Cámaras cardiacas con relación VD/VI < 1. Cardiomegalia. Aorta de calibre normal, con placas de ateroma parcialmente calcificadas. Ateromatosis coronaria. Restantes vasos mediastínicos sin alteraciones. Mediastino con adenopatías necróticas paratraqueales derechas de hasta 12 mm, un conglomerado adenopático paratraqueal derecho de 27 mm de diámetro mayor, y una masa subcarinal de hasta 50 mm con extensión al hilio derecho que engloba sin estenosar el bronquio principal derecho. Otras adenopatías necróticas cervicales derechas de hasta 15 mm. Derrame pleural derecho moderado e izquierdo leve, ambos con signos de loculación. Leve derrame pericárdico. Árbol traqueo-bronquial principal permeable. Cambios postquirúrgicos de lobectomía inferior izquierda. Atelectasia del LID y atelectasias subsegmentarias de lóbulo medio y superior derechos. Opacidades parcheadas en vidrio esmerilado bilaterales. En estas condiciones, no se identifican condensaciones parenquimatosas. Esqueleto torácico con lesiones líticas en vértebras, esternón y escápula izquierda. Sonda enteral avanzada infradiafragmática.

Impresión diagnóstica:
Examen sin evidencias de tromboembolismo pulmonar agudo. Control de cáncer de pulmón con adenopatías cervicales, mediastínicas e hiliares a derecha, masa subcarinal con extensión al hilio derecho y múltiples lesiones de aspecto secundario del esqueleto torácico. Signos sugerentes de hipertensión pulmonar. Derrame pleural bilateral con signos de loculación. Leve derrame pericárdico. Atelectasias del pulmón derecho. Opacidades parenquimatosas parcheadas en vidrio esmerilado bilaterales, inespecíficas.